Antecedentes:
Tumor maligno de tejidos blandos del miembro inferior, control de nódulos pulmonares. Se cuenta con examen de abril de 2018.

Hallazgos:
Vía aérea principal permeable. Leve dilatación bronquial en los lóbulos inferiores. Nódulos pulmonares sólidos en los segmentos apical del lóbulo superior derecho (imagen 53) de 5 mm y en el segmento basal anterior del lóbulo inferior derecho (imagen 170). Otros nódulos de 4 mm en el segmento basal anterior del lóbulo inferior derecho (imagen 190), en la língula (imagen 182) y del segmento basal anterior del lóbulo inferior derecho (imagen 199) de 3 mm, todos sin variaciones significativas. Varios nódulos subpleurales pulmonares bilaterales, los mayores a derecha, algunos calcificados. No se observa derrame pleural ni focos de condensación. Se ha resuelto las opacidades en vidrio esmerilado en el pulmón derecho vistas previamente. Grandes vasos mediastínicos permeables y de calibre conservado, con placas de ateroma calcificadas parietales aórticas y en el origen de los troncos supraaórticos. Corazón de tamaño normal. No se observa derrame pericárdico. No se observa adenopatías. Muy pequeña hernia hiatal por deslizamiento. No se observa lesiones óseas destructivas.

Impresión:
Nódulos pulmonares y subpleurales bilaterales, estables. Resolución de los focos de vidrio esmerilado pulmonares derechos. Ateromatosis aórtica.